Descripción de hallazgos: Tráquea y bronquios principales de calibre normal, permeables. No se identifican lesiones nodulares pulmonares sospechosos ni áreas de condensación. Granuloma calcificado apical derecho, benigno. Banda atelectásica subsegmentaria en lóbulo inferior izquierdo. Superficies pleurales y pericardio sin alteraciones. Grandes vasos mediastínicos de calibre normal. Origen común de AC común izquierda y del tronco arterioso braquiocefálico. Corazón de tamaño normal. No se identifican adenopatías en mediastino. No observo lesiones óseas de aspecto agresivo en esqueleto torácico.
Impresión: Examen sin hallazgos patológicos.